TC de tórax

Descripción de hallazgos:
Árbol tráqueo-bronquial principal permeable. Tubo de pleural bien situado a la altura de la ventana aortopulmonar en relación al neumotórax. Condensación de los segmentos basales del lobulo inferior derecho. Bulas apicales bilaterales, a derecha miden hasta 24 mm. Pequeña bula de 7 mm apical izquierda. No se observan focos de condensación ni nódulos a izquierda. No se observa linfonodos mediastínicos aumentados de tamaño. Cavidades cardiacas de tamaño normal, sin derrame pleural. Grandes vasos mediastínicos de trayecto y calibre normal. Enfisema subcutáneo pared torácica derecha.

Impresión:
Neumotórax masivo derecho con drenaje pleural bien posicionado. Leve derrame pleural derecho no hemático. Bulas apicales bilaterales de mayor tamaño a derecha.